TC de tórax
Descripción de hallazgos: Árbol traqueo-bronquial principal permeable. Pequeña imagen nodular endotraqueal sugerente de secreción mucosa. Pulmones sin imágenes de condensación. Se aprecian opacidades pleuroparenquimatosas bilaterales en los ápices pulmonares que causan retracción, sin calcificaciones. Otro pequeño foco de similares características en el segmento superior del LII. Escasas opacidades irregulares y reticulares subpleurales en lóbulos inferiores, de predominio derecho, con aisladas bronquiolectasias por tracción. No se observa panal. Nódulos pulmonares sólidos bilaterales, los de mayor tamaño miden 4 mm por ejemplo en el LII (imagen 181) y LSD (imagen 73). También se aprecian otros nódulos subpleurales con bordes poligonales de hasta 7 mm compatibles con linfonodos, por ejemplo en el LSI (imagen 85 y 133). Pericardio sin alteraciones. Corazón de tamaño normal. Grandes vasos mediastínicos de trayecto y calibre normales. No se observa linfonodos mediastínicos aumentados de tamaño. Esqueleto torácico sin lesiones. Monorrena derecho. Lesiones redondeadas hipodensas renales derechas y hepáticas, sugerentes de quistes. Pequeña calcificación mamaria izquierda.
Impresión diagnóstica: Pequeños nódulos pulmonares bilaterales, de naturaleza indeterminada. Opacidades pleuroparenquimatosas en lóbulos superiores, que pueden corresponder a una fibroelastosis pleuropulmonar. Leves cambios fibróticos pulmonares bibasales.